Hallazgos:
Aorta torácica permeable y de calibre conservado, con algunas placas de ateroma parietales. No se observa imágenes espontáneamente hiperdensas ni flap de disección. Origen de troncos supraaórticos permeables. Tronco de la arteria pulmonar de calibre normal. No se observa defectos de llene sugerentes de trombo-embolía pulmonar en las ramas principales. Crecimiento de la aurícula izquierda. No se observa derrame pericárdico. Linfonodos mediastínicos paratraqueales inferiores derechos, subcarinales e hiliares bilaterales levemente aumentados de tamaño hasta 10 mm. Vía aérea principal permeable. Foco de relleno alveolar que comprometen la región central del lóbulo medio y los segmentos basales del lóbulo inferior derecho, mayor en el segmento basal medial, asociados a vidrio esmerilado circundante, engrosamiento septal y del intersticio axial y algunas densidades centrolobulillares mal definidas, especialmente en el lóbulo inferior derecho. También hay leve engrosamiento septal pero de menor cuantía en el lóbulo inferior izquierdo. No se observa nódulos pulmonares sospechosos. No se observa derrame pleural. Esqueleto torácico sin lesiones destructivas.

Impresión:
Focos de relleno alveolar y vidrio esmerilado en lóbulo medio y lóbulo inferior derecho que pudieran ser de origen inflamatorio y/o corresponder a hemorragia alveolar. Linfonodos mediastínicos e hiliares levemente aumentados de tamaño. Ateromatosis aórtica.